Informe de TC de tórax

Antecedentes clínicos CIV y estenosis subaórtica operada y re operada con plastía aórtica el año 2017. Estenosis supravalvular aórtica alta y del arco transverso en control. Hallazgos. Válvula aórtica de aspecto tricuspídeo con apertura sistólica conservada, sin calcificación de los velos. La medida de la raíz aórtica son: Anillo valvular aórtico de 18 x 18 mm, . Seno de valsalva 29mm Unión sino tubular de 14 mm. Se observa origen alto de arterias coronarias , inmediatamente caudal a la unión sino tubular y del area de estenosis supra valvular . Aorta tubular ascendente con área estenótica supra valvular inmediatamente distal de la unión sino tubular, con diámetros de 15 x 15 mm. Posee una extensión cefalocaudal de 10 mm. La aorta ascendente media y distal recupera calibre y mide 23 mm. Arco aórtico derecho, que desplaza levemente la tráquea hacia la izquierda. Cayado aórtico de 20 mm. No hay evidencia áreas de estenosis del arco ni en istmo aórtico. Origen conjunto de ambas arterias carótidas comunes, de origen independiente de la subclavia derecha, y arteria subclavia izquierda aberrante de curso retro esofágico, con discreta dilatación diverticular proximal. Aorta torácica descendente levemente elongada en segmento proximal, sin evidencia de estenosis Cardiomegalia, con dilatación ventricular izquierda de 50 mm y dilatación ventricular derecha de 50 mm. Dilatación de la arteria pulmonar de 30 mm. Hipertrofia biventricular leve. cambios postquirúrgicos en tracto de salida y CIV operada. Se observa adecuado calibre del tracto de salida ventricular izquierdo en sístole, con rodete muscular completo. Miocardio de impregnación homogénea. Pericardio fino, sin derrame. Parche denso entre VD y el esternón. Cerclajes esternales en buena ubicación. Material denso quirúrgico en mediastino anterior. Tráquea y bronquios de calibre normal. Pequeño lóbulo ácigos como variante. No se identifican áreas de condensación. No se identifica derrame pleural.

Impresión:
Cambios postquirúrgicos de CIV y de estenosis subvalvular operada. Estenosis supra valvular en aorta tubular ascendente asociado a arco aórtico derecho y arteria subclavia izquierda aberrante. Signos de hipertensión pulmonar. Hipertrofia miocárdica y dilatación biventricular.